Tomografía computada de tórax

Hallazgos:
Árbol traqueo-bronquial principal permeable. Áreas de vidrio esmerilado bilateral, parcheadas y patrón de atenuación en mosaico de distribución peribroncovascular y predominio en regiones superiores, que determina bronquiectasias y bronquiolectasias por tracción, sin cambios respecto a estudio previo. Algunos nódulos centrolobulillares en vidrio esmerilado con predominio en lóbulos medio y superior derecho. Los quistes ubicados en el lóbulo superior derecho y lóbulo medio no han presentado cambios significativos. No se observa focos de condensación ni nódulos sospechosos. Superficie pleural y pericárdica sin alteraciones. Corazón de tamaño normal. Grandes vasos mediastínicos de calibre normal. El tronco arteria pulmonar mide 28 mm. Placas ateromatosas aórticas calcificadas. No se observa linfonodos mediastínicos mayores de 10 mm. Esqueleto torácico no se observan lesiones traumáticas ni destructivas. Shunt espleno - renal izquierdo, inespecífico.

Impresión diagnóstica:
Control de enfermedad pulmonar difusa sin evidencia de progresión, sus características son compatibles con neumonitis por hipersensibilidad en etapa crónica. Ateromatosis aórtica.